TC de tórax

Hallazgos:
Vía aérea principal permeable. No se observa focos de condensación. Cambios de aspecto postactínicos en la periferia del lóbulo superior derecho y lóbulo medio, sin variaciones. Leve enfisema centrolobulillar bilateral. Persisten algunos pequeños nódulos pulmonares bilaterales, que no han variado en número ni tamaño respecto a examen previo. No se observa derrame pleural. Grandes vasos del mediastino de trayecto conservado. Aumento de calibre del tronco de la arteria pulmonar, mide 35 mm. Corazón de tamaño normal. Linfonodos mediastínicos de tamaño normal. Linfonodo hiliar derecho de 10 mm, sin cambios. Fracturas costales de aspecto antiguo bilaterales. Esqueleto torácico sin lesiones destructivas.

Impresión:
Examen sin cambios significativos.